TC de tórax

Hallazgos:
Examen técnicamente adecuado, con buena opacificación de la arteria pulmonar y sus ramas. Defecto de llenado parcial rodeado de contraste en la trifurcación de la rama lobar superior derecha y otro pequeño defecto en la rama para el segmento basal medial del lóbulo inferior derecho, compatibles con trombos. Tronco de la arteria pulmonar de 29 mm de diámetro. Cámaras cardiacas de tamaño conservado, con relación VD/VI < 1. No se observa derrame pericárdico. Aorta de trayecto y calibre normal. Leve ateromatosis aórtica. Catéter venoso yugular derecho con extremo distal en vena cava superior. No se observan linfonodos mediastínicos aumentados de tamaño. Derrame pleural laminar izquierdo. No se identifica neumotórax. Árbol traqueo-bronquial principal permeable. Tubo endotraqueal con extremo distal a 32 mm de la carina. Han aumentado significativamente el compromiso pulmonar multifocal, afecta todos los segmentos pulmonares, actualmente la mayoría del compromiso corresponde a condensación, mayor en lóbulos inferiores y a derecha, asociado algunas zonas de "empedrado". Esqueleto torácico sin lesiones infiltrativas ni traumáticas evidentes. Resolución del enfisema de las partes blandas de la región cervical derecha. Sonda enteral con extremo distal infradiafragmático. Disminución de la densidad difusa del hígado y pequeña nefrolitiasis izquierda no obstructiva.

Impresión diagnóstica:
Tromboembolismo pulmonar agudo de rama lobar superior derecha y segmentaria basal derecha, sin signos de sobrecarga ventricular derecha. Aumento del compromiso pulmonar multifocal. Ateromatosis aórtica. Esteatosis hepática. Nefrolitiasis izquierda no obstructiva.